Hallazgos: Examen limitado por artefacto de movimiento. En estas condiciones se observa. Árbol traqueo-bronquial principal permeable. Leve enfisema paraseptal sin cambios. Persiste similar magnitud el leve engrosamiento septal y del intersticio axial, más acentuado hacia las bases, de aspecto congestivo. Foco de condensación pseudonodular en el segmento basal anterior del LID y otro en el segmento superior del LII. Moderado derrame pleural derecho, de mayor cuantía respecto estudio previo. Superficie pleural izquierda y pericardio sin alteraciones. Cardiomegalia a expensas del VI, con relación VD/VI < 1. Ateromatosis coronaria. Tronco de la arteria pulmonar de 31 mm, de mayor diámetro respecto a examen previo, en este estudio sin contraste. Grandes vasos mediastínicos de calibre conservado. Ateromatosis de la aorta, arco aórtico y vasos supraaórticos sin variación. Adenopatía paratraqueal inferior derecha de 15 mm de eje menor, sin cambios. Fractura antigua del octavo y noveno arco costal derecho. Pequeña hernia hiatal. Hernia de la línea media supraumbilical con protrusión de tejido adiposo al saco herniario, sin cambios ni signos de complicación.
Impresión: Signos de congestión pulmonar. Moderado derrame pleural derecho Patrón atípico para COVID-19. Cardiomegalia. Ateromatosis aortocoronaria. Hernia hiatal y hernia de la línea media supraumbilical